TC de tórax

Hallazgos:
En el segmento superior del lóbulo inferior derecho, adherida a la pleura se observa un nódulo de 2.3 x 2.1 cm., de contorno lobulado con mínimo broncograma aéreo en su interior. Esta lesión tiene 30 UH en los cortes sin contraste y realza hasta 60 luego de la inyección. El tejido adiposo extrapleural y los planos musculares se observan normales. Superficies óseas adyacentes sin alteración. Nódulo de 4 mm. en el segmento anterior del lóbulo superior izquierdo. Nódulo de 3 mm. en segmento anterior del lóbulo superior derecho. Superficies pleurales normales. Grandes vasos de configuración y calibre conservado. Corazón de tamaño normal. Linfonodos mediastínicos e hiliares normales.

Impresión diagnóstica:
Nódulo pulmonar derecho de 23 mm. Se sugiere considerar estudio histológico. Pequeños nódulos pulmonares en los lóbulos superiores de naturaleza indeterminada.